Informe de TC de tórax
Descripción de hallazgos: Árbol tráqueo-bronquial principal permeable. Grandes vasos mediastínicos de trayecto y calibre normal. Pulmones bien insuflados, sin imágenes de condensación. Bandas de aspecto cicatricial, de predominio en bases, lóbulo medio y língula, que provocan tracción de algunos bronquios segmentarios, no observándose bronquectasias propiamente tal. Engrosamiento liso, difuso y bilateral del intersticio periférico y axial, con imágenes en manguito peribronquial, probablemente de origen congestivo. Nódulo de 4mm en lóbulo superior derecho. Placas pleurales calcificadas pequeñas. Otros nódulos sólidos en lóbulo superior derecho, de aspecto indeterminado, todos menores de 4mm. No se observa derrame pleural. Linfonodos mediastínicos en ventana aortopulmonar y subcarinal, aumentados de tamaño, hasta 15mm de diámetro menor. Corazón aumentado de tamaño, con leve derrame pericárdico. Ateromatosis cálcica aórtica y coronaria.
Impresión: Engrosamiento difuso del intersticio lo que puede estar en contexto de una congestión pulmonar de origen cardiaco. Nódulos pulmonares de aspecto indeterminado menores de 4mm. Bandas cicatriciales en bases y zonas medias pulmonares. Algunos linfonodos mediastínicos aumentados de tamaño.